Tomografía computada de tórax

Antecedentes:
Obs la Calle hace un.

Hallazgos:
Aorta ascendente de trayecto y calibre conservado. Pared aórtica de grosor normal, sin cambios inflamatorios. Troncos supraaórticos de trayecto y calibre normales. No hay evidencia de cambios inflamatorios, dilatación o estenosis. Arterias vertebrales de calibre normal. La aorta ascendente mide 26 mm, el cayado 20 mm y la aorta descendente 18 mm. El tronco de la arteria pulmonar de calibre normal, mide 24 mm. Corazón de tamaño normal. No se observan adenopatías hiliares o mediastínicas. Tráquea y bronquios permeables. Parénquima pulmonar sin focos de condensación o nódulos mayores de 3 mm. Granuloma calcificado izquierdo. No se observa derrame pleural. Estructura ósea sin lesiones destructivas o infiltrativas.

Impresión diagnóstica:
Examen sin hallazgos sugerentes de estenosis aórtica, de troncos supraaórticos o cambios inflamatorios arteriales.